TC de tórax
Hallazgos: Árbol traqueo-bronquial principal permeable. Algunas bronquiectasias cilíndricas en el lóbulo inferior izquierdo. Pulmones adecuadamente insuflados, sin imágenes de condensación. Nódulo sólido 4 mm en el segmento lateral del lóbulo medio (imagen 194). No se observa nódulos sospechosos. Superficies pleurales y pericardio sin alteraciones. Corazón de tamaño normal. Calcificaciones coronarias. Grandes vasos mediastínicos de trayecto y calibre normales. Calcificaciones parietales aórticas. Menor tamaño de la vena yugular interna izquierda. No se observa linfonodos mediastínicos aumentados de tamaño. Pequeña hernia hiatal por deslizamiento. Esqueleto torácico sin lesiones destructivas. Focos de enostosis en columna dorsal inferior y lumbar. Acuñamiento leve y cambios degenerativos en columna lumbar.
Impresión: Pequeño nódulo pulmonar del lóbulo medio, inespecífico. Ateromatosis aortocoronaria. Pequeña hernia hiatal por deslizamiento.